Hallazgos:
Tráquea y bronquios permeables, de calibre normal. Parénquima pulmonar de estructura conservada, sin focos de condensación ni nódulos mayores de 3 mm. No se observa derrame pleural. Grandes vasos de trayecto normal. El tronco de la arteria pulmonar mide 25 mm. Arterio-esclerosis aórtica. Corazón de tamaño normal. Pericardio sin alteraciones. Linfonodos hiliares y mediastínicos normales. Nódulo mamario izquierdo de 20 mm. de diámetro.

Impresión diagnóstica:
Examen de tórax sin hallazgos significativos. Nódulo mamario izquierdo. Arterio-esclerosis aórtica.